Hallazgos: Árbol traqueo-bronquial principal permeable. Pulmones adecuadamente insuflados, no se observa imágenes de condensación. Fina banda atelectásica en lóbulo superior derecho. No se observa nódulos sospechosos. Finas opacidades nodulares agrupadas en el segmento inferior de la língula, con aspecto de bronquiolitis. Dilataciones bronquiales cilíndricas leves en la língula y lóbulo superior derecho. Superficies pleurales y pericardio sin alteraciones. Corazón de tamaño normal. Grandes vasos mediastínicos de trayecto y calibre normales. No se observan linfonodos mediastínicos aumentados de tamaño. Esqueleto torácico sin lesiones traumáticas ni infiltrativas evidentes. Espondilosis dorsal. Nódulo tiroideo izquierdo de 13 mm.
Impresión: Nódulo tiroideo izquierdo. Leve dilataciones bronquiectásicas, pequeño foco de bronquiolitis.